INFORME DE TC DE TÓRAX

HALLAZGOS:
La masa central del lóbulo inferior izquierdo ha aumentado discretamente de tamaño, en el examen previo, medía 1.7 cm. de diámetro mayor y en el examen actual mide 1.8 cm. en este mismo diámetro. Los múltiples nódulos pulmonares visibles en ambos lóbulos permanecen de similar tamaño y en similar número, no observando nuevos nódulos. Tenue engrosamiento de los septos interlobulillares en ambas bases pulmonares, sin variaciones. No observo derrame pleural. A nivel del mediastino persiste el engrosamiento mal delimitado que fue descrito en el estudio previo, sin observar nuevas lesiones y sin variaciones significativas. La aorta y la arteria pulmonar son de calibre normal. Corazón de tamaño normal. No observo alteraciones pericárdicas. Persisten las múltiples lesiones escleróticas esqueléticas, de similares características que en estudio previo.

IMPRESIÓN DIAGNÓSTICA:
Control de Ca pulmonar etapa IV, con leve aumento de tamaño de la masa principal. Resto de las lesiones permanecen estables.